Informe de TC de tórax
Hallazgos: Árbol traqueo-bronquial principal permeable. Engrosamiento de paredes bronquiales. Pulmones sin imágenes de condensación. Áreas de retículo subpleural asociado a bronquiolectasias por tracción de leve predominio en lóbulos superiores. Algunas zonas de panal en la regiones superiores que se confunden con enfisema. Relativo respeto de los senos costofrénicos posteriores. Enfisema centrolobulillar y paraseptal de predominio en la regiones superiores. Nódulo sólido de 6 mm en el segmento superior del LID (imagen 126). Nódulos sólido de 4 mm y 5mm en el segmento superior de LII (imagen 133 y 137). Nódulo poligonal de 7 mm en la cisura menor, con aspecto de linfonodo. Superficies pleurales y pericardio sin alteraciones. Corazón de tamaño normal. Grandes vasos mediastínicos de tamaño y calibre normal. Ateromatosis calcificada aórtica, vasos supraaórticos y coronaria. No se observan adenopatías mediastínicas mayores a 10 mm. Esqueleto torácico sin lesiones traumáticas ni infiltrativas evidentes.
Impresión: Enfermedad pulmonar intersticial difusa con elementos de fibrosis, con patrón inconsistente con neumonia intersticial usual. Se sugiere considerar causas secundarias. Enfisema pulmonar. Nódulos pulmonares bilaterales, inespecíficos. Ateromatosis aórtica y coronaria.